DESCRIPCIÓN DE HALLAZGOS: Disección aórtica conocida, la que se extiende desde el arco aórtico, distal al origen de la arteria subclavia izquierda, hacia distal, persiste con falso lumen permeable, no han aparecido signos de rotura ni dilatación significativa, presenta varios puntos de reentrada. Los troncos supraaórticos, así como la arteria renal izquierda se originan del lumen falso, persisten permeables y sin signos de disección. Prótesis valvular aórtica y de aorta ascendente, sin cambios. No se observa colecciones paravalvulares. No se observa derrame pleural ni pericárdico. Corazón de tamaño aumentado por dilatación del VI. Engrosamiento de los velos de la válvula mitral. El origen de las arterias coronarias está permeable, el tronco izquierdo presenta una placa parcialmente calcificada que no determina estenosis significativa. La arteria CD es de trayecto elongado y tortuoso, es el vaso dominante. Ha aparecido una colección mediastínica anterior extrapericárdica, que mide 20 x 71 x 97 mm en sus diámetros transverso, anteroposterior y longitudinal, respectivamente, con densidad líquida (17UH), sin cambios inflamatorios del tejido adiposo adyacente, ubicada anterior a la aorta ascendente y las cámaras cardíacas derechas. Vía aérea principal permeable. No se identifican focos de condensación ni nódulos pulmonares sospechosos. Bronquiolectasias y mínimos cambios fibróticos en el segmento superior del lóbulo inferior izquierdo. No se observa linfonodos mediastínicos aumentados de tamaño. Alambres de esternotomía continuos. Pequeños elementos de densidad metálica en el mediastino superior, sin cambios. Esqueleto torácico sin lesiones traumáticas ni infiltrativas evidentes. Incurvación escoliótica de columna dorsal superior de convexidad izquierda.
IMPRESIÓN DIAGNÓSTICA: Control de disección aórtica Stanford A operada, con disección residual sin cambios. Colección líquida mediastínica anterior. Dilatación ventricular izquierda.